Tomografía computada de tórax

Hallazgos:
Árbol traqueo-bronquial principal permeable. Pulmones sin imágenes de condensación. Persisten los nódulos cavitados con paredes irregulares, en los lóbulos superior e inferior derechos y un pequeño nódulo en el LSI, sin cambios respecto a su tamaño. La lesión quística del lóbulo medio, mide 16 mm, sin cambios significativos. No han aparecido nuevos nódulos pulmonares. Ha aparecido un leve neumotórax derecho en relación a los cambios postquirúrgicos de metastasectomía del lóbulo superior. Los cambios postquirúrgicos a izquierda no presentan alteraciones. No se observa derrame pleural ni pericárdico. Corazón de tamaño normal. Grandes vasos mediastínicos de trayecto y calibre normales. No se observa linfonodos mediastínicos aumentados de tamaño. Esqueleto torácico sin lesiones traumáticas ni infiltrativas evidentes. Reservorio de quimioterapia pectoral izquierdo con extremo distal en vena cava superior.

Impresión:
Control de Ca de recto etapa IV, con aparición de leve neumotórax en relación a los cambios postquirúrgicos del LSD. Resto del estudio sin cambios significativos.